TC de tórax

Hallazgos:
Vía aérea principal permeable. Nódulos sólidos subpleurales de hasta 9 mm del lóbulo inferior derecho y del lóbulo superior izquierdo (imagen 211, 263,182) sin cambios. Nódulos sólidos intraparenquimatosos del segmento anterior del LSD de 5 mm (imagen 161) y del segmento superior del lóbulo inferior izquierdo (imagen 160) sin cambios. Opacidad nodular subsólida en vidrio esmerilado del segmento superior del lóbulo inferior derecho de 4mm (imagen 219). Pequeños nódulos calcificados derechos, sin cambios. No hay presencia de nuevos nódulos ni condensaciones. Superficies pleurales y pericardio conservadas. Corazón de tamaño normal. Calcificaciones coronarias. Grandes vasos mediastínicos permeables. Calcificaciones en aorta descendente y en vasos supraaórticos. Reservorio de quimioterapia con extremo de catéter en vena cava superior. No se observa linfonodos mediastínicos aumentados de tamaño. Pequeño nódulo tiroideo derecho de 7 mm, descrito en exámenes previos. Esqueleto torácico sin lesiones de aspecto agresivo.

Impresión diagnóstica:
Control de nódulos pulmonares, estables. Ateromatosis coronaria y aórtica.